Hallazgos: Aorta torácica de trayecto conservado en todos sus segmentos, con diámetro normal, desde la aorta descendente hacia distal, en todos sus segmentos. Medidas de la aorta: Segmento Medida (mm) Anillo valvular aórtico 29 Porción sinusal 44 Unión sino-tubular 27 Aorta ascendente proximal 30 Aorta ascendente distal 34 Arco aórtico transverso 29 Arco aórtico distal 34 Istmo 31 Aorta descendente 39 Aorta infradiafragmática 25 Aorta a la altura del tronco celíaco 31 (20 de lumen) Aorta a la altura de la arteria mesentérica superior 27 (16 de lumen) Aorta a la altura de las arterias renales 28 (18 de lumen) Tronco de la arteria pulmonar de 26 mm de diámetro. Hematoma intramural de la aorta torácica que se extiende distal a la emergencia de la arteria subclavia izquierda hacia la aorta infradiafragmática, que disminuye en menos del 50% el lumen efectivo de dicha arteria, identificándose una úlcera penetrante a nivel de T10, en el aspecto lateral derecho, con un defecto intimal de 3mm, y extravasación del medio de contraste de 15mm de diámetro en el espesor de la capa muscular del vaso. Corazón de tamaño normal. Linfonodos mediastínicos de tamaño normal. Superficies pleurales y pericardio sin alteraciones. Árbol traqueo-bronquial principal permeable. Pulmones adecuadamente insuflados, sin imágenes de condensación ni nódulos. Atelectasias subsegmentarias basales derechas. Esqueleto torácico sin lesiones.
Impresión: Hematoma intramural de la aorta descendente, con una úlcera penetrante a nivel de T10.